Descripción de hallazgos:
El examen confirma la presencia un trombo parcialmente oclusivo que se extienden desde ambos troncos venosos, ocupando parcialmente la luz de la vena cava superior proximal, casi completamente la luz de la vena cava distal y a nivel de la unión con el atrio derecho, donde dicho trombo presenta un pequeño componente intracavitario. Indicación de las venas ácigos y en 1000 ácigos, que presenta flujo colateral hacia la vena cava inferior. Defecto parcialmente oclusivo en la rama para el lóbulo inferior derecho de arteria pulmonar. Aorta torácica de calibre normal. Ambas venas subclavias permeables. Corazón de tamaño normal. En imágenes de abdomen superior se observa cicatrices parenquimatosas de ambos riñones, con atrofia de estos. Tráquea y grandes bronquios permeables, pulmones insuflados, pequeñas imágenes de impactación mucosa bronquiolar. Dilatación cilíndrica del bronquio segmentario en lóbulo inferior izquierdo. Numerosos linfonodos mediastínicos, adenopatía paratraqueal derecha de 14 mm.

Impresión:
Trombosis parcialmente oclusiva de la vena cava superior, con extensión a ambos troncos venosos. Signos de tromboembolismo pulmonar. Adenopatía mediastínica. Numerosos cicatrices parenquimatosas renales.